Tomografía computada de tórax
Hallazgos: Árbol tráqueo-bronquial principal permeable. Grandes vasos mediastínicos de trayecto y calibre normal. Pulmones bien insuflados, sin imágenes de condensación. Numerosos nódulos pulmonares bilaterales, el de mayor tamaño 8 mm. en el lóbulo medio y en el basal posterior del lóbulo inferior izquierdo de 9 mm, ambos con imágenes de broncograma en su espesor. No se observa derrame pleural. No se observa linfonodos mediastínicos aumentados de tamaño. Corazón de tamaño normal.
Impresión: Nódulos pulmonares bilaterales de naturaleza indeterminada, estables en relación a estudio previo. Se sugiere mantener en control.